TOMOGRAFÍA COMPUTADA DE TÓRAX

HALLAZGOS:
Tráquea y bronquios principales permeables. Secreciones traqueobronquiales. Leve enfisema pulmonar centrolobulillar bilateral. Algunas bronquiectasias cilíndricas, tapones mucosos bilaterales y nódulos centrolobulillares algunos de configuración de árbol en brote, más evidentes en lóbulo medio y lóbulo inferior derecho. No se identifican imágenes de condensación. Pequeño nódulo pulmonar de 6 mm en segmento basal posterior del lóbulo inferior derecho. No se observa derrame pleural. Pericardio sin alteraciones. Corazón de tamaño normal. Calcificaciones y stents en arterias coronarias. Grandes vasos mediastínicos de calibre normal. Aorta torácica elongada, con placas parietales calcificadas. No se identifican adenopatías en mediastino ni hiliares. Cambios degenerativos de la columna dorsolumbar. Cálculos caliciares bilaterales, con los de mayor tamaño a derecha que miden hasta 10mm.

IMPRESIÓN:
Pequeño nódulo pulmonar basal derecho de naturaleza indeterminada. Leve enfisema pulmonar bilateral. Signos de enfermedad inflamatoria de vía aérea pequeña. Ateromatosis aortocoronaria. Nefrolitiasis.